Descripción de hallazgos:
Árbol tráqueo-bronquial principal permeable. Dos nódulos de 2 mm en el segmento anterior del LSD, de 3 mm en el segmento lateral del lóbulo medio, calcificado de 4 mm en el segmento superior del LII y de 2 mm en el segmento basal posterior del LII. Todos ellos sin cambios significativos respecto a examen previo. Nódulo de 3 mm en el segmento lateral del lóbulo medio, apenas perceptible en examen previo (1 mm de diámetro), de 3 mm en el segmento basal medial del LID (en examen previo medía 2 mm), paracisural de 3 mm en el segmento lateral del lóbulo medio, no visualizado en examen previo, y de 3 mm en el segmento basal posterior del LII (en examen previo medía 2 mm). Densidades lineales de aspecto residual en lóbulo medio y língula. Superficies pleurales y pericardio sin alteraciones. Corazón de tamaño normal. Grandes vasos mediastínicos de trayecto y calibre normales. No se observa linfonodos mediastínicos aumentados de tamaño. Esqueleto torácico sin alteraciones significativas.

Impresión:
Pequeños nódulos pulmonares, algunos estables respecto a examen previo y otros con signos de crecimiento.